Hallazgos: Tráquea y bronquios permeables, de calibre conservado. Nódulo en vidrio esmerilado en el lóbulo superior derecho de 15 mm (imagen 66). Nódulo de 15 mm en vidrio esmerilado en este mismo lóbulo (imagen 77). Tenue opacidad en vidrio esmerilado en el segmento superior del lóbulo inferior izquierdo. Banda atelectásica subsegmentaria en lóbulo inferior izquierdo. No se observan focos de condensación. Superficies pleurales normales, sin derrame. Circulación pulmonar conservada. En aorta torácica de trayecto y calibre normal. Vena cava superior izquierda persistente con ausencia tronco braquiocefálico izquierdo. Imágenes focales hiperdensas en el parénquima hepático, la mayor de ellas de 20 mm. No se identifican lesiones óseas. Imagen nodular con densidad tejido adiposo en el espesor del músculo dorsal ancho derecho.
Impresión: Opacidades nodulares en vidrio esmerilado del lóbulo superior derecho. Podrían ser de origen inflamatorio, por lo que se sugiere controlar en 3 meses. Lesiones focales hepáticas hipervasculares de naturaleza indeterminada.